TC de tórax
Descripción de hallazgos: Tráquea y bronquios permeables, de calibre normal. Enfisema pulmonar de predominio centrolobulillar moderado mayor en los lóbulos superiores. No se observan nódulos sospechosos. Opacidades en vidrio esmerilado en los lóbulos inferiores mayor a izquierda inespecífico. No se observan focos de condensación. Grandes vasos de trayecto y calibre conservado. Corazón de tamaño normal. Pericardio sin alteraciones. Linfonodos hiliares y mediastínicos de tamaño normal.
Impresión: Moderado enfisema pulmonar. Opacidades en vidrio esmerilado inespecífico en las regiones basales.